TC de tórax

Hallazgos:
Árbol tráqueo-bronquial principal permeable. Con tubo endotraqueal con extremo distal a nivel de la carina. Grandes vasos mediastínicos de trayecto y calibre normal. Ha aumentado de tamaño el foco de condensación del lóbulo inferior izquierdo y han aparecido nuevos focos en el lóbulo superior e inferior derecho. Engrosamiento del intersticio peribronquial axial, asociado a áreas parcheadas en vidrio esmerilado.No se observa neumotorax. No se observa linfonodos mediastínicos aumentados de tamaño. Corazón de tamaño normal.

Impresión:
Compatible con neumonia multifocal. Engrosamiento del intersticio peibronquial axial y áreas en vidrio esmerilado que pueden estar en el contexto de congestión pulmonar.